Descripción de hallazgos: Árbol traqueo bronquio principal permeable. No observo nódulos sospechosos en el parénquima pulmonar. Granuloma calcificado de 4 mm en lóbulo superior izquierdo. No observo lesiones óseas. En el mediastino no hay adenopatías. Corazón y los grandes vasos de calibre y trayecto normal. Ateromatosis calificada de la aorta.
Impresión: Sin evidencias de extensión intratorácica de su enfermedad neoplásica de base.